TOMOGRAFÍA COMPUTADA DE TÓRAX

ANTECEDENTES:
Cáncer de la unión gastroesofágica.. Se dispone tomografía computada de febrero del 2017.

HALLAZGOS:
Tráquea y bronquios de calibre normal, permeables. No se observa focos de condensación ni nódulos pulmonares. Algunas atelectasias en banda de aspecto crónico en língula y segmento basal anteromedial del lóbulo inferior izquierdo. No hay evidencias de derrame pleural. Corazón de tamaño normal. Arteria pulmonar de calibre conservado. Aorta de calibre normal, con placas de ateroma parcialmente calcificadas parietales. No se identifica adenopatías. Persiste engrosamiento parietal concéntrico de la unión esofagogástrica, con leve dilatación proximal. No se han agregado lesiones óseas destructivas.

IMPRESIÓN:
Examen sin evidencias de diseminación al tórax por su enfermedad base. Ateromatosis aórtica.